TC de tórax

Hallazgos:
Árbol traqueo-bronquial principal permeable. Pulmones adecuadamente insuflados, sin imágenes de condensación ni nódulos. Pequeños engrosamientos pleurales bilaterales. No se observa derrame pleural. Corazón de tamaño normal. Placas ateromatosas calcificadas aórticas, vasos supraórticos y coronarias. Grandes vasos mediastínicos de trayecto y calibre normales. No se observan linfonodos mediastínicos aumentados de tamaño. Pequeña hernia hiatal por deslizamiento. Esqueleto torácico sin lesiones traumáticas ni infiltrativas.

Impresión:
Ateromatosis aórtica y coronarias. Pequeña hernia hiatal.